Descripción de hallazgos: Árbol traqueo-bronquial principal permeable. Moderado enfisema centrolobulillar y paraseptal. Opacidades en vidrio esmerilado y reticulares periféricas, con mayor compromiso posterior en lóbulos inferiores, asociado a algunas bronquiectasias por tracción. No se observa panal. No se identifican focos de condensación ni nódulos sospechosos. Pequeño nódulo sólido de 4 mm en el segmento anterior del lóbulo superior izquierdo (imagen 100). Superficies pleurales y pericardio sin alteraciones. Corazón de tamaño normal. Grandes vasos mediastínicos de trayecto y calibre normal con algunas placas calcificadas aórticas. Adenopatías hiliares de hasta 11 mm a derecha. No se identifican lesiones óseas en el tórax. Nódulos tiroideos bilaterales, el mayor en el lóbulo derecho, mide 20 mm en el eje mayor axial. Pequeño aneurisma sacular de la arteria esplénica parcialmente calcificado, mide 8 mm. Ensanchamiento cisural hepático que muestra contexto de hepático crónico inicial. Hernia hiatal por deslizamiento y hernia diafragmática posterior derecha de contenido graso.
Impresión: Moderado enfisema pulmonar y signos de enfermedad pulmonar difusa, con elementos de fibrosis, en contexto de hábito tabáquico. Pequeño nódulo pulmonar superior izquierdo, de naturaleza indeterminada. Pequeñas adenopatías hiliares, inespecíficas. Ateromatosis aórtica. Nódulos tiroideos bilaterales. Signos de daño hepático crónico.